Informe de TC de tórax
Hallazgos: Se logra adecuado contraste a nivel de arteria pulmonar y ramas segmentarias, en los que no se observan defectos de llene sugerentes de trombos. Arteria pulmonar a nivel de la bifurcación de calibre normal, tiene un diámetro de 29 mm. Resto de grandes vasos mediastínicos de trayecto y calibre normales. Calcificaciones en la pared aórtica. Corazón de tamaño normal. No se observa desviación de septo y con relación VD/VI menor a 1. Árbol tráqueo-bronquial principal permeable. Moderado engrosamiento bronquial mayor en los lóbulos inferiores y tenue patrón en mosaico del parénquima que sugiere obstrucción de la vía aérea. Leve engrosamiento septal en los lóbulos superiores. Derrame pleural bilateral de leve cuantía, algo mayor a izquierda. Atelectasias subsegmentarias y leve condensación en lóbulos inferiores y en língula. Opacidad nodular de 6 mm en el segmento basal lateral del lóbulo inferior derecho (imagen 213) No se observa linfonodos mediastínicos aumentados de tamaño. Hernia hiatal por deslizamiento con gran parte del estómago en el tórax. Edema del plano celular subcutáneo. Imagen de aspecto quístico renal izquierdo de 36 mm.
Impresión diagnóstica: Examen sin evidencia de tromboembolismo pulmonar. Signos inflamatorios bronquiales y sugerentes de obstrucción de la vía aérea distal. Algunos hallazgos de edema intersticial leve. Derrame pleural bilateral de leve cuantía. Atelectasias bibasales y en língula. Ateromatomatosis aórtica. Hernia hiatal.